INFORME DE TC DE TÓRAX

DESCRIPCIÓN DE HALLAZGOS:
La vena yugular interna derecha se observan disminuida de calibre con flujo filiforme en la región inferior del cuello. Se observan venas colaterales dilatadas de moderado calibre que alcanzan la vena subclavia derecha. El tronco venoso braquiocefálico derecho presenta un trombo periférico que se extiende por la vena cava superior, disminuyendo levemente su calibre. La vena cava superior presenta disminución moderada de su calibre en la unión con venoatrial. En el lado izquierdo la vena yugular interna se observa disminuida de calibre con oclusión en su extremo distal. Disminución de calibre leve a moderada en el tercio medio del tronco venoso braquiocefálico izquierdo . Venas subclavias y axilares permeables, de calibre normales, sin signos de estenosis o trombos. Vena cava inferior permeable, de calibre conservado. Corazón de tamaño normal, sin trombos intracavitarios. Derrame pericárdico leve. No hay evidentes signos de tromboembolismo pulmonar. Circulación colateral por la pared torácica. Linfonodos mediastínicos e hiliares de tamaño normal. Tráquea y bronquios permeables. Derrame pleural bilateral leve, simétrico. Calcificaciones lparenquimatosas periféricas en el lóbulo inferior derecho. Bloque vertebral dorsal superior. Cambios degenerativos de columna.

IMPRESIÓN DIAGNÓSTICA:
Estenosis de ambas yugulares internas. Trombo periférico en tronco venoso braquiocefálico derecho y vena cava superior. Estenosis moderada de la vena cava superior en su extremo distal. Leve a moderada estenosis del tronco venoso braquiocefálico izquierdo. Leve derrame pericárdico. Leve derrame pleural bilateral.